TC de tórax
Hallazgos: Árbol traqueo-bronquial principal permeable. No se observan imágenes de condensación. Nódulos pulmonares, sin cambios respecto a estudio previo, el mayor de ellos de 6 mm en el segmento basal lateral del lóbulo inferior derecho (imagen 180). Superficies pleurales y pericardio sin alteraciones. Corazón de tamaño normal. Grandes vasos mediastínicos de calibre y trayecto conservados. El nódulo mediastínico superior prevascular con pequeñas calcificaciones en su interior no presenta cambios Lóbulo tiroideo izquierdo de menor tamaño y ubicación inferior. Esqueleto torácico sin lesiones infiltrativas evidentes. Cambios degenerativos de columna dorsolumbar.
Impresión diagnóstica: Nódulos pulmonares, sin cambios respecto estudio previo.